Informe de TC de tórax
Hallazgos: Síndrome febril, nefrectomía reciente. Se cuenta con examen de 20 agosto para comparar. Vía aérea principal permeable. No se observa focos de condensación. Atelectasia de los segmentos basales del lóbulo inferior izquierdo y del segmento basal posterior del lóbulo inferior derecho. Derrame pleural bilateral moderado, sin signos de complicación. Grandes vasos mediastínicos permeables y de calibre normal. Calcificaciones parietales aórticas. Corazón de tamaño normal. Calcificación del anillo mitral. No se observa derrame pericárdico. Tampoco se identificaron adenopatía. Catéter central derecho con extremo en vena cava superior. Sonda enteral avanzada a estómago. Sin lesiones óseas de carácter agresivo.
Impresión: Derrame pleural bilateral moderado. Ateromatosis aórtica.